Descripción de hallazgos:
Árbol tráqueo bronquial principal permeable. Pulmones sin imágenes de condensación. Opacidad pulmonar focal alargada peribroncovascular, con algunas bandas parenquimatosas retráctiles en la periferia, ubicada en el segmento apical del lóbulo superior derecho, de 19 mm (imagen 87). Otra opacidad pulmonar focal peribronquiolar de 7 mm en el segmento anterior del lóbulo superior izquierdo (imagen 109). Nódulo pulmonar sólido de 4 mm en el segmento basal posterior del lóbulo inferior derecho (imagen 224). Tenues densidades micronodulares poco definidas de hasta 3 mm en el lóbulo inferior izquierdo. Algunas bandas atelectásicas bIbasales. Superficies pleurales y pericardio sin alteraciones. Corazón de tamaño normal. Calcificaciones en arterias coronarias. Grandes vasos mediastínicos de trayecto y calibre normales. Calcificaciones parietales del cayado y aorta descendente. No se observa linfonodos mediastínicos aumentados de tamaño. Esqueleto torácico sin lesiones traumáticas ni infiltrativas evidentes. No se observa derrame pleural ni neumotórax. Nódulos tiroideos izquierdos de hasta 16 mm, uno de ellos con calcificaciones gruesas. Pequeñas hernias diafragmáticas posteriores bilaterales, con contenido adiposo.

Impresión diagnóstica:
Opacidades pulmonares focales y nódulos pulmonares bilaterales, de naturaleza indeterminada. Ateromatosis aortocoronaria. Nódulos tiroideos izquierdos.